Tomografía computada de tórax

Descripción de hallazgos:
Árbol traqueo-bronquial principal permeable. Dilatación de tráquea y bronquios principales. Dilatación sacular con contenido aéreo de 20 mm paratraqueal inferior izquierda que impresiona comunicada al aspecto superior del bronquio fuente izquierdo, posiblemente divertículo. Pequeño traqueaocele posterolateral derecho con Pérdida de la arquitectura pulmonar, especialmente de los lóbulos superiores, con presencia de masas sólidas retractiles bilaterales, levemente hiperdensas, con algunas calcificaciones en su espesor a derecha. Ambas se encuentran rodeadas de nódulos y micronódulos agrupados y también se observa micronódulos subpleurales bilaterales. Opacidad relleno alveolar subpleural de 15 mm segmento basal anterior del lóbulo inferior derecho. Áreas de engrosamiento pleural irregular bilaterales. No se observa derrame pleural, Bronquiolectasias por tracción asociadas a opacidades en vidrio esmerilado y retículo intralobulillar hacia las bases. Bula de 13 mm de diámetro en segmento apical izquierdo. Corazón de tamaño normal. Grandes vasos mediastínicos de trayecto y calibre normales. No se observa linfonodos mediastínicos aumentados de tamaño, Esqueleto torácico sin lesiones traumáticas ni infiltrativas evidentes.

Impresión:
Los hallazgos son compatibles con silicosis, con características de fibrosis masiva progresiva.